Tomografía computada de tórax

Hallazgos:
Árbol tráqueo-bronquial principal permeable. Grandes vasos mediastínicos de trayecto y calibre normal. La lesión cavitada del lóbulo inferior izquierda ha disminuido de tamaño y presenta un drenaje en su espesor bien situado. También se observa disminución de tamaño de la condensación adyacente. Persiste leve derrame pleural ipsilateral. No se observan nódulos pulmonares. Linfonodos mediastínicos e hiliares izquierdos sin cambios Corazón de tamaño normal. Prótesis gastro esofágica. Sonda enteral avanzada hasta abdomen.

Impresión:
Disminución de tamaño de la lesión cavitada basal izquierda. Leve derrame pleural izquierdo. Prótesis esofágica distal.